TC de tórax
Hallazgos: Tráquea y bronquios principales permeables. Nódulo pulmonar de 3 mm. en segmento ápico posterior del lóbulo superior izquierdo. Nódulo inferior a 2 mm. en segmento medial del lóbulo medio. No se observa derrame pleural. En el mediastino no hay evidentes adenopatías. Escasa calcificaciones en arterias coronarias. Aorta de calibre normal. No observo derrame pericárdico. Reservorio de quimioterapia en pared torácica superior izquierda, catéter con extremo distal de la vena cava superior.
Impresión: Pequeños nódulos pulmonares de naturaleza indeterminada.